INFORME DE TC DE TÓRAX

HALLAZGOS:
Árbol traqueo-bronquial principal permeable. Pulmones adecuadamente insuflados, sin imágenes de condensación ni nódulos sospechosos. Superficies pleurales y pericardio sin alteraciones. Corazón de tamaño normal. Grandes vasos mediastínicos de trayecto y calibre normales. Ateromatosis aórtica. No se observan linfonodos mediastínicos aumentados de tamaño. Esqueleto torácico sin lesiones de aspecto agresivo. Hernia de Bochdalek derecha con contenido adiposo, sin cambios. Marcapasos en la zona pectoral izquierda con 2 electrodos continuos con sus extremos en aurícula y ventrículo derechos. En las porciones visibles del abdomen se identifica aumento difuso de la densidad hepática, de mayor magnitud que en estudio previo.

IMPRESIÓN:
Ateromatosis aórtica. Hernia de Bochdalek derecha, sin cambios. Aumento difuso de la densidad hepática, inespecífico.